TOMOGRAFÍA COMPUTADA DE TÓRAX

HALLAZGOS:
Examen técnicamente adecuado, con buena opacificación de la arteria pulmonar y sus ramas. No se observa defectos de llene en el árbol arterial pulmonar principal ni en sus ramas, compatibles con trombos. Vasos mediastínicos de calibre normal, la aorta ascendente mide 30 mm y el tronco de la arteria pulmonar 25 mm. Corazón de tamaño normal, con una relación ventrículo derecho - ventrículo izquierdo menor de 1. Quiste pericardico derecho sin cambios significativos. No se observa derrame pericárdico. No se observan linfonodos mediastínicos aumentados de tamaño. Árbol traqueo bronquial principal permeable. Algunas áreas de enfisema paraseptal de los lóbulos superiores y centro - lobulillar del segmento superior del lóbulo inferior izquierdo. Pequeño nódulo calcificado de 3 mm en el segmento lingular superior, de aspecto benigno. Finas bandas densas de aspecto atelectásico en el segmento inferior y lingular. Discretas áreas de retículo de lóbulos inferiores, de predominio posterior, que pueden estar en contexto del decúbito. No se observa derrame pericárdico. Esqueleto torácico sin lesiones. En los cortes visualizados se observa el riñón derecho aumentado de tamaño, sin lograr visualizarse el riñón izquierdo.

IMPRESIÓN:
Examen negativo para el tromboembolismo pulmonar. Quiste pericárdico derecho, sin cambios significativos con respecto a examen previo.